Informe de TC de tórax
Descripción de hallazgos: Vía aérea central principal permeable. Derrame pleural severo a derecha, con atenuación cercana a 0 UH, que provoca desviación del mediastino a izquierda y atelectasia completa del pulmón derecho. No se identifica engrosamiento pleural ni imágenes nodulares pleurales. Leve derrame pleural izquierdo. Pulmón izquierdo con pequeños focos de atenuación en vidrio esmerilado en el segmento ápico-posterior del lóbulo superior. Nódulo de 7 mm en el segmento apico-posterior del lóbulo superior (imagen 55). Leve enfisema paraseptal de predominio hacia el ápice, con bula apical de 26 mm. Corazón de tamaño normal. Mínima cantidad de líquido pericárdico. Calcificaciones coronarias. Grandes vasos mediastínicos de calibre y trayecto normales. Ateromatosis cálcica aórtica. Imagen hipodensa periférica en el lumen de la vena vertebral izquierda. No se observa linfonodos mediastínicos aumentados de tamaño. Moderada ascitis y nódulo sólido suprarrenal derecho de 18 mm. Esqueleto torácico sin lesiones traumáticas ni infiltrativas evidentes.
Impresión diagnóstica: Severo derrame pleural derecho con atelectasia masiva ipsilateral. Leve derrame pleural izquierdo y leve derrame pericárdico. Áreas de atenuación en vidrio esmerilado en lóbulo superior izquierdo, que puede estar en el contexto de patología inflamatoria. Nódulo pulmonar izquierdo, inespecífico. Enfisema pulmonar leve. Imagen hipodensa en vena vertebral izquierda, que puede corresponder a pequeño trombo o a artefacto por flujo. Ateromatosis cálcica aorto-coronaria. Nódulo suprarrenal derecho. Moderada ascitis.